Informe de TC de tórax
Hallazgos: Examen técnicamente limitado por incapacidad de la paciente de poder cooperar. Árbol tráqueo-bronquial principal permeable. Grandes vasos mediastínicos de trayecto y calibre normal. Pulmones hipoinsuflados. Opacidades pulmonares en lóbulos segmentos posteriores de ambos pulmones que
Impresión: No se observa linfonodos mediastínicos aumentados de tamaño. Corazón de tamaño normal. :